Tomografía computada de tórax
Descripción de hallazgos: Árbol traqueo-bronquial permeable. Ha aparecido una opacidad en vidrio esmerilado en el segmento basal medial del lóbulo inferior derecho. Nódulo solido subpleural de 3 mm en el segmento posterior del lóbulo superior derecho (Imagen 92), estable. No han aparecido otros nódulos. Quiste aéreo en el segmento basal lateral del lóbulo inferior izquierdo, sin cambios, inespecífico. Superficie pleural y pericardio sin alteraciones. Corazón de tamaño normal. Grandes vasos mediastínicos de calibre y trayecto normal. No se observa linfonodos mediastínicos aumentados de tamaño. Esqueleto óseo sin lesiones traumáticas ni infiltrativas. Reservorio de quimioterapia en región pectoral derecha, con su extremo distal en la vena cava superior. Pequeño nódulo hipodenso tiroideo derecho de 4 mm, sin cambios.
Impresión: Aparición de foco de vidrio esmerilado basal derecho, probablemente de origen inflamatorio. Pequeño nódulo del lóbulo superior derecho sin cambios con respecto a examen previo. Nódulo tiroideo derecho, sin cambios.